Hallazgos:
Tráquea y bronquios permeables. Engrosamiento bronquial en el lóbulo superior derecho. Opacidades en vidrio esmerilado y de condensación de distribución peribronquial en el lóbulo superior derecho, el mayor de ellos de 2,4 cm. Nódulo de 5 mm, bien definido en el lóbulo inferior izquierdo (imagen 86). Nódulo de 3 mm en el lóbulo medio (imagen 83). No se observa derrame pleural. Opacidades hipoventilatorias posteriores bilaterales. Grandes vasos del mediastino de trayecto y calibre conservado. Linfonodos mediastínicos de tamaño dentro de límites normales. Linfonodos axilares aumentados de tamaño, más evidentes a derecha. No se identifican lesiones óseas.

Impresión diagnóstica:
Focos de condensación en vidrio esmerilado en el foco superior derecho compatibles con un compromiso infeccioso. En el diagnóstico etiológico se sugiere considerar infección por hongos según el contexto clínico. Pequeños nódulos pulmonares de naturaleza indeterminada. Adenopatías axilares.